TC DE TÓRAX

HALLAZGOS:
Árbol traqueo-bronquial principal permeable. Extensos foco de condensación multifocales, con mayor compromiso de los segmentos apical y posterior del lóbulo superior derecho, segmentos superior y basal posterior del lóbulo inferior derecho y en el segmento apico-posterior del lóbulo superior izquierdo, asociados a opacidad de esmerilado circundante a las condensaciones. Otros pequeños focos de condensación nodulares en los segmento restante del lóbulo inferior derecho y en el segmento superior del lóbulo inferior izquierdo. No se observa derrame pleural ni neumotórax. Corazón de tamaño normal, sin derrame pericárdico. Grandes vasos mediastínicos de trayecto y calibre normales. No se observan linfonodos mediastínicos ni axilares mayores de 10 mm. En el esqueleto torácico no se observan lesiones óseas destructivas. Leves cambios degenerativos dorsales.

IMPRESIÓN:
Neumopatía multifocal, caracterizado por extensos focos de condensación, con hallazgos inespecíficos para neumonía por Covid 19, se debe incluir este y otros diagnósticos diferenciales.